TC de tórax

Descripción de hallazgos:
Contraste adecuado de la arteria pulmonar y sus ramas, no se observaron defectos de llenado compatibles con trombos. Tronco de la arteria pulmonar de calibre normal. Corazón de tamaño normal, calcificaciones en arteria coronaria DA. No se observa derrame pericárdico. Tampoco derrame pleural ni adenopatías. Vía aérea principal permeable. Leve enfisema pulmonar paraseptal y centrolobulillar. No se observa focos de condensación ni nódulos pulmonares de aspecto sospechoso. Sin lesiones óseas de carácter agresivo. Cambios degenerativos vertebrales y acuñamiento de los cuerpos T7 y T8.

Impresión:
Sin evidencia tromboembolismo pulmonar. Ateromatosis coronaria. Acuñamiento de vértebras dorsales medias.